Descripción de hallazgos:
Tráquea y bronquios permeables, de calibre conservado. Parénquima pulmonar de estructura normal. Los nódulos descritos en estudio del año 2010 no presentan cambios de tamaño ni morfología. No se observan otras imágenes nodulares pulmonares. No se observan focos de condensación. Superficies pleurales normales. Grandes vasos de configuración y calibre conservado. Corazón de tamaño normal. Linfonodos mediastínicos sin alteraciones.

Impresión diagnóstica:
Examen sin hallazgos sugerentes de diseminación secundaria en el tórax.